TC de tórax

Hallazgos:
Tráquea y grandes bronquios permeables. Atelectasia cicatricial del lóbulo superior derecho. Persiste numerosos nódulos compatible con implantes pulmonares bilaterales. Nódulo en lóbulo inferior derecho mide 20 mm versus 25 mm en estudio previo (imagen 196). Nódulo del lóbulo inferior izquierdo mide 14 mm, versus 16 mm estudio previo (imagen 182). Nódulo del lóbulo inferior izquierdo mide 10 mm, versus 13 mm estudio previo (imagen 218). El resto de los nódulos permanece sin mayores variaciones con respecto a control previo, no se demostró nódulos nuevos. Corazón y grandes vasos mediastínicos de calibre y trayecto normal, no observo adenopatías mediastínicas. No se demostró lesiones óseas de tipo destructivas.

Impresión:
Neoplasia diseminada con numerosos implantes pulmonares que muestran disminución de tamaño con respecto a tomografía previa.